INFORME DE TC DE TÓRAX

HALLAZGOS:
Adecuada opacificación de arteria pulmonar, la que se observa de calibre normal a nivel de su tronco principal (28mm). Defectos de llene compatibles con trombos, en las rama para el lóbulo superior e interlobar derecha, rama principal izquierda y sus ramas para el lobulo superior e interlobar, con extensión segmentaria. Cavidades cardiacas de tamaño normal, con relación ventrículo derecho/izquierdo menor a uno, normal. Aorta toracica permeable, de trayecto y calibre habitual. Traquea y bronquios principales permeables. Tubo endotraqueal con su extremo distal a menos de 1 cm de la carina. Imagen circunferencial en relación a la traquea en su porción mas cefálica, de densidad de aprox 66, que pudiese corresponder a edema o a un pequeño hematoma a este nivel. Linfonodos mediastínicos, paratraqueales y paraaórticos de tamaño dentro de límites normales. Densidad difusa en vidrio esmerilado en ambos campos pulmonares, hallazgo que pudiese ser secundario a escasa inspiración . Extenso derrame pleural derecho, anfractuoso y loculado, en el aspecto posterior de la cavidad pleural. No se observan signos de neumotórax.

IMPRESIÓN:
Extenso tromboembolismo pulmonar bilateral que compromete ramas principales y secundarias, según lo descrito, sin signos de sobrecarga del ventrículo derecho. Extenso derrame pleural derecho con signos de loculación. Engrosamiento de la pared traqueal superior sugerente de edema o un pequeño hematoma endotraqueal alto.